INFORME DE TC DE TÓRAX

HALLAZGOS:
Examen técnicamente adecuado, con buena opacificación de la arteria pulmonar y sus ramas. Artefactos de movimiento. No se observan defectos de llene endovasculares en el árbol arterial pulmonar que sugieran trombos. Tronco de la arteria pulmonar de 28 mm de diámetro. Grandes vasos mediastínicos sin alteraciones. Corazón aumentado de tamaño. Pericardio sin alteraciones. No se observan linfonodos mediastínicos aumentados de tamaño. Derrame pleural bilateral, mayor a izquierda. Condensación en los segmentos basales de ambos lóbulos inferiores y de la língula. Árbol traqueo-bronquial principal permeable. Fractura por aplastamiento de cuerpo vertebral T7. Fractura del cuerpo esternal, de 9 costilla izquierda y de la región inferior de la escápula izquierda.

IMPRESIÓN:
Examen sin evidencias de tromboembolismo pulmonar. Moderada derrame pleural bilateral, mayor a izquierda. Condensación basal bilateral. Cardiomegalia. Fractura por aplastamiento de cuerpo vertebral T7. Fractura del cuerpo esternal, de 9 costilla y escápula izquierda.